Descripción de hallazgos:
Moderado Neumotórax izquierdo asociado a colapso parcial del pulmón ipsilateral. Mediastino bien posicionado. Grandes vasos mediastínicos de trayecto y calibre normal. Aorta de calibre y trayecto normal, sin evidencias de lesiones traumáticas. Árbol tráqueo-bronquial principal permeable. Tubo endotraqueal bien posicionado. Opacidades en vidrio esmerilado periféricas en el LSD. Focos periféricos de condensación gravitatorio dependientes de ambos pulmones. Vía venosa subclavia derecha con extremo distal insinuado en aurícula derecha. No se observa derrame pleural. No se observa linfonodos mediastínicos aumentados de tamaño. Corazón de tamaño normal. Fracturas vertebrales dorsales bajas. No se identifican fracturas costales.

Impresión:
Moderado neumotórax izquierdo. Fracturas vertebrales.